TOMOGRAFÍA COMPUTADA DE TÓRAX

HALLAZGOS:
Arbol tráqueo bronquial principal permeable, con algunas secreciones endotraqueales. Parénquima pulmonar sin imágenes de condensación Tenues opacidades en bandas apicales de aspecto residual. Nódulo sólido subpleural de 3 mm. en el segmento apical del LSD, compatible con linfonodo. Nódulo calcificado de 3 mm. en el segmento apical del LSI, benigno. No se observan linfonodos mediastínicos aumentados de tamaño. Corazón de tamaño normal. Pericardio sin alteraciones. Grandes vasos mediastínicos de trayecto y calibre normales. No se observa derrame pleural. Esqueleto torácico sin lesiones destructivas. Calcificaciones discales multisegmentarias.

IMPRESIÓN:
Examen sin evidencias de diseminación torácica de primario conocido.